Tomografía computada de tórax
Hallazgos: Árbol tráqueo-bronquial principal permeable. Grandes vasos mediastínicos de trayecto y calibre normal. Pulmones bien insuflados, sin imágenes de condensación. En ambas bases se observa tenue engrosamiento intersticial intralobulillar y opacidades en vidrio esmerilado y algunas bronquiolectasias, más evidente a derecha. No se observa panalización. Enfisema paraseptal en región apical izquierda. Micronodulo calcificado ubicado en el segmento basal posterior del LII, de 2 mm, de aspecto benigno. Micronodulo ubicado en el segmento lateral del LM, de 2 mm. Placa pleural calcificada de 10 mm en el lóbulo inferior derecho. No se observa derrame pleural. Linfonodos mediastínicos levemente aumentados de tamaño. Corazón de tamaño levemente aumentado. Nódulo tiroideo derecho de 8 mm. Reservorio de quimioterapia en hemitórax izquierdo, con extremo distal del catéter en vena cava superior.
Impresión diagnóstica: Sin signos de compromiso secundario de su patología de base. Enfermedad pulmonar intersticial, sin patrón específico de UIP. Enfisema paraseptal apical izquierdo, leve. Nódulo tiroideo derecho.